Tomografía computada de tórax

Descripción de hallazgos:
Árbol traqueo-bronquial principal permeable. Pulmones sin imágenes de condensación. Se observa nódulo sólido de 8 mm, en el segmento apical del LSD (imagen 75), sin cambios con respecto a estudio previo. No se observan otros nódulos mayores de 5 mm. Leve enfisema centrolobulillar de predominio en los lóbulos superiores. Superficies pleurales y pericardio sin alteraciones. Corazón de tamaño normal. Grandes vasos mediastínicos de calibre y trayecto normales. Linfonodos mediastínicos levemente aumentados de tamaño. Espondilosis dorsal multisegmentaria. Esqueleto torácico sin lesiones traumáticas ni infiltrativas. Nódulo de mama derecha de 26 mm con engrosamiento del tejido celular subcutáneo, asociado a adenopatías axilares que miden hasta 19 mm, de similares características que en el estudio anterior. Nódulo cutáneo anterior derecho de 11 mm. Leve aumento de volumen tiroideo, particularmente a derecha.

Impresión diagnóstica:
Nódulo mamario derecho concordante con antecedente de primario conocido. Nódulo segmento apical del LSD estable. Leve enfisema centrolobulillar.